TC de tórax
Descripción de hallazgos: Vía aérea principal permeable. No se observa focos de condensación ni nódulos pulmonares de carácter sospechoso. Superficie pleural lisa, sin derrame. Grandes vasos mediastínicos de calibre normal. Corazón de tamaño normal, sin derrame pericárdico. Calcificaciones en arterias coronarias. Linfonodos mediastínicos de tamaño normal, algunos con calcificaciones pequeñas. En particular, no se observa nódulos en el mediastino anterior. Sin lesiones óseas de carácter agresivo. Infiltración adiposa de la musculatura paravertebral dorsal. Imágenes hipodensas hepáticas de aspecto quístico.
Impresión: Ateromatosis coronaria.